TOMOGRAFÍA COMPUTADA DE TÓRAX
DESCRIPCIÓN DE HALLAZGOS: Árbol traqueo-bronquial principal permeable. No se observa imágenes de condensación. Nódulos pulmonares bilaterales de hasta 5 mm, sin cambios (imágenes 136, 166, 198, 213, 204), la mayoría con características de linfonodo intrapulmonar. Persiste discreto retículo basal en lóbulo medio y segmento lingular inferior, sin cambios. No se identifica derrame pleural ni pericárdico. Corazón de tamaño normal. Calcificación de la válvula mitral. Grandes vasos mediastínicos de calibre y trayecto normales. Ateromatosis aortocoronaria y de vasos supraaórticos. No se observan linfonodos mediastínicos aumentado de tamaño. Fractura de la plataforma superior del cuerpo vertebral de T12. Cambios degenerativos de columna dorsal.
IMPRESIÓN: Nódulos pulmonares bilaterales de naturaleza indeterminada, sin cambios. Discreto retículo bibasal sin cambios significativos respecto estudio previo. Fractura de T12.